Hallazgos. Tráquea y bronquios principales permeables. Tráqueocele posterolateral derecho. Atelectasia cicatricial del lóbulo superior izquierdo y segmento apical del lóbulo inferior derecho, con estructuras bronquiales agrupadas y dilatadas. En lóbulo inferior derecho y lóbulo medio se observa zonas de mayor transparencia con elementos vasculares disminuidos en número y calibre, en coincidencia con discreta dilatación y aumento de grosor de las paredes bronquiales. Finas bandas cicatriciales en el segmento lingular inferior . Aorta de trayecto y calibre normales, con abundante placas calcificadas en su pared. Tronco de la arteria pulmonar de calibre en límite normal superior ( 30 milímetros). Calcificaciones en territorio de arterias coronarias. Corazón de tamaño normal. No se observa derrame pleural.

Impresión:
Atelectasia cicatricial del lóbulo superior derecho y segmento apical del lóbulo inferior derecho. Bronquiectasias y signos indirectos de bronquiolitis constrictiva en el pulmón derecho. Ateromatosis cálcica aórtica y coronaria.